Tomografía computada de tórax
Hallazgos: Árbol traqueo-bronquial principal permeable. Algunos tapones mucosos en vía aérea periférica del segmento anterior del LSD. Leve engrosamiento y dilatación bronquial en lóbulo medio y lóbulos inferiores. No se observa focos de condensación ni nódulos de carácter sospechoso. Nódulo de 4 mm adyacente a la cisura menor (imagen 146), que impresiona corresponder linfonodo. Bandas atelectásicas en la língula, lóbulo medio y lóbulo inferior izquierdo. Escasos enfisema centrolobulillar en el LID. Superficies pleurales y pericardio sin alteraciones. Corazón de tamaño normal. Grandes vasos mediastínicos de calibre y trayecto normales. Placas de ateromas calcificadas aórticas y origen de los vasos supraaórticos. No se observan linfonodos mediastínicos aumentados de tamaño Esqueleto torácico sin lesiones traumáticas ni infiltrativas evidentes.
Impresión: Examen sin evidencias de diseminación de primario conocido. Bronquiectasias bilaterales. Escaso enfisema pulmonar. Ateromatosis aórtica.